Tomografía computada de tórax

Hallazgos:
Tráquea y bronquios fuentes permeables. Engrosamiento difuso de las paredes bronquiales, con abundantes tapones mucosos en la vía aérea periférica, especialmente en las bases. Algunas densidades lineales y centrolobulillares tenues en vidrio esmerilado en lóbulo medio, língula y lóbulo inferior izquierdo. No se observa focos de condensación ni nódulos pulmonares de carácter sospechoso, tampoco signos de enfermedad intersticial. Menor densidad de parénquima pulmonar, con disminución de calibre de las estructuras vasculares. No se observa derrame pleural. Grandes vasos mediastínicos de calibre normal. Calcificaciones parietales en la raíz aórtica. Corazón de tamaño normal, no se observa derrame pericárdico. Linfonodos mediastínicos normales. Sin lesiones óseas de carácter destructivo. Pseudoarticulación entre primer y segundo arcos costales a derecha.

Impresión:
Signos inflamatorios de la vía aérea bilaterales y posible bronquiolitis constrictiva.